INFORME DE TC DE TÓRAX

HALLAZGOS:
Arbol traqueobronquial principal permeable. En la actualidad se observan numerosos nódulos pulmonares sólidos bilaterales, algunos con cavitaciones. Algunos han disminuído significativamente de tamaño y en otros se observa disminución del componente cavitario. El nódulo de mayor tamaño ubicado en segmento posterior del lóbulo superior izquierdo, mide 14 mm (medía 15 mm), No se identifica aparición de nuevas lesiones. Persisten linfonodos periesofágicos de hasta 12 mm, sin cambios. Se observa engrosamiento parietal de aspecto neoplásico en esófago distal y cardias, con endoprótesis con extremo distal en cámara gástrica, sin cambios en el posicionamiento de la prótesis. Grandes vasos mediastínicos de trayecto y calibre normales. Corazón de tamaño normal. No se observa derrame pericárdico. Calcificaciones en la aorta, arterias coronarias y velos valvulares mitral y aórtico. Glándula tiroides aumentada de tamaño, sin cambios. Persisten algunos nódulos hipodensos con calcificaciones. Fracturas costales derechas de aspecto antiguo.

IMPRESIÓN:
Control de nódulos pulmonares bilaterales compatibles con implantes secundarios, con disminución de tamaño leve respecto a examen previo. Engrosamiento parietal neoplásico gástrico y de esófago distal, con adenopatías regionales y endoprótesis bien situada. Resto del estudio sin variaciones significativas.